Tomografía computada de tórax
Descripción de hallazgos: Árbol tráqueo-bronquial principal permeable. Grandes vasos mediastínicos de trayecto y calibre normal. Condensación con disminución de volumen en el lóbulo inferior izquierdo que compromete segmento superior, basal posterior y lateral. No se observan focos de necrosis o cavitación. Opacidades hipoventilatorias basales derechas. Leve derrame pleural a izquierdo. Nódulos pulmonares pequeños bilaterales, el mayor de ellos de 5 mm ubicado en el segmento superior del lóbulo inferior derecho. No se observan signos de neumotórax. Linfonodos mediastínicos levemente aumentados de tamaño. Corazón de tamaño normal. Calcificaciones en arterias coronarias y en el arco aórtico. Cambios de aspecto degenerativos en columna dorsal.
Impresión: Condensación en el lóbulo inferior izquierdo concordante con neumonia. Derrame pleural izquierdo leve Pequeños nódulos pulmonares de naturaleza indeterminada. Aterosclerosis aórtica y coronaria.